Informe de TC de tórax
Descripción de hallazgos: Aorta torácica permeable y de calibre conservado, con algunas placas de ateroma parcialmente calcificadas parietales en arco y aorta ascendente. No se observa imágenes sugerentes ulceración, de flap de disección o trombos en su interior Tronco de la arteria pulmonar de calibre normal, sin defectos sugerentes de trombos en las ramas arteriales pulmonares centrales. Corazón de tamaño normal, sin evidencias de trombos intracavitarios. Linfonodos mediastínicos de tamaño normal. Ascenso del hemidiafragma izquierdo. Vía aérea principal permeable. Leve engrosamiento de las paredes bronquiales bilateral, mayor a derecha. No se observa imágenes de condensación. Enfisema paraseptal y centrolobulillar bilateral. Opacidad pulmonar focal apical izquierda parcialmente calcificada, asociada a algunos fenómenos de retracción, que mide aproximadamente 11 mm. Heterogeneidad de la atenuación del parénquima pulmonar, con áreas hipodensas con menor densidad vascular, especialmente en el lóbulo inferior derecho. No se observa derrame pleural. Nódulo sólido de 14 mm en el plano adiposo subcutáneo de la pared torácica anterior izquierda, de bordes bien delimitados, sin alteraciones del tejido circundante.
Impresión: Ateromatosis cálcica aórtica leve. Enfisema pulmonar. Algunos signos de bronquiolitis constrictiva. Nódulo sólido subcutáneo izquierdo anterior de naturaleza indeterminada.